DESCRIPCIÓN DE HALLAZGOS:
Ascenso del hemidiafragma derecho. Atelectasias subsegmentarias bibasales, en língula y lóbulo medio, con mayor compromiso del lóbulo inferior derecho. No se observa focos de condensación ni nódulos pulmonares sospechosos. Pequeña placa pleural parcialmente calcificada en el lóbulo superior derecho. Corazón de tamaño normal. Calcificaciones en el plano valvular aórtico. La aorta ascendente mide 41 mm. Restantes vasos mediastínicos de calibre y trayecto normales. Ateromatosis aórtica y de troncos supraaórticos. No se observa linfonodos mediastínicos aumentados de tamaño. Lesiones osteolíticas en 3° arco costal anterior derecho y cuerpos vertebrales de T10 y T11, con fractura por aplastamiento del cuerpo vertebral de T10. Fracturas de aspecto antiguo del 4°, 5° y 6° arcos costales anteriores derechas.

IMPRESIÓN DIAGNÓSTICA:
Lesiones osteolíticas en cuerpos vertebrales de T10 y T11 y del 3° arco costal anterior derecho de aspecto agresivo, sugerentes de metastásis. Dilatación de aorta ascendente. Ateromatosis aórtica y de troncos supraaórticos. Pequeña placa pleural calcificada derecha, inespecíficas.